TC DE TÓRAX
HALLAZGOS: Árbol traqueo-bronquial principal permeable. Morfología de la tráquea intratorácica en vaina de sable. Pulmones hipoinsuflados. Opacidades de relleno alveolar, con imágenes en árbol en brote ubicados en el segmento ápico-posterior del lóbulo superior izquierdo y segmentos basales del lóbulo inferior izquierdo. Engrosamiento peribronquial de predominio central. Bronquiectasias cilindricas en los segmentos lingular inferior y lóbulo inferior izquierdo, algunas con impactación mucosa principalmente en el segmento lingular. Pequeños nódulos pulmonares menores a 2 mm calcificados de predominio en el lóbulo inferior izquierdo. Nódulos calcificados subpleurales en el segmento basal anterior del lóbulo inferior izquierdo de 7 y 6 mm respectivamente. Superficies pleurales sin alteraciones. Corazón de tamaño normal. Pericardio sin alteraciones. Vena cava superior izquierda persistente con tronco venoso presente, drena a la AI. El tronco de la arteria pulmonar mide 32 mm. Placas de ateroma calcificadas en el arco aórtico, anillo valvular aórtico, mitral y coronarias. No se identifican linfonodos mediastínicos aumentados de tamaño. Cambios degenerativos de la columna dorsal y articulaciones costo-esternales de las primeras costillas. Nódulo hipodenso en el lóbulo tiroideo derecho de 17 mm. Nódulo suprarrenal derecho de 34 mm, con contenido adiposo, sugerente de mielolipoma.
IMPRESIÓN DIAGNÓSTICA: Alteración difusa de la via aerea con focos de bronquiolitis en segmentos ápico-posterior y lingular del lóbulo superior izquierdo y bronquiectasias de predominio en los segmentos basales del lóbulo inferior izquierdo asociado a engrosamiento bronquial de predominio central. Signos de hipertensión pulmonar. Nódulo tiroideo derecho. Nódulo suprarrenal derecho compatible con mielolipoma.